TC DE TÓRAX

HALLAZGOS:
Árbol tráqueo-bronquial principal permeable. Pequeño traqueocele Pulmones de estructura normal, sin nódulos. Superficies pleurales normales Grandes vasos mediastínicos de calibre normal. Como variante se observa una vena cava izquierda persistente que drena en el seno coronario. Linfonodos mediastínicos, hiliares y parietales sin alteraciones. Corazón de tamaño normal.

IMPRESIÓN:
Examen sin hallazgos significativos.